Tomografía computada de tórax
Hallazgos: Tubo de traqueostomía con extremo distal a 55 mm. de la carina. Arbol tráqueo bronquial principal permeable. Atelectasias parciales de ambos lóbulos inferiores asociado a tapones mucosos en bronquios segmentarios a este nivel. No se observa atelectasia del lóbulo superior derecho. Persiste el ascenso del hemidiafragma derecho sin cambios significativos con respecto a estudio previo. Discreto derrame pleural a derecha de menor cuantía que en examen previo. Ha aumentado levemente el derrame pleural a izquierda. No se observa derrame pericárdico. Corazón de tamaño normal. Grandes vasos mediastínicos de calibre y trayectos conservados. Imagen de defecto de llene parcial de vena yugular derecha que podría deberse a artefacto de flujo a un trombo. Catéter venoso subclavio derecho con extremo distal en vena cava superior. Linfonodos subcarinales de hasta 11 mm. Sonda enteral con extremo distal en asas de yeyuno. Esqueleto óseo sin alteraciones. Sonda enteral con extremo distal en asas de yeyuno. Esqueleto óseo sin alteraciones.
Impresión: Atelectasias parciales de ambos lóbulos inferiores asociado a tapones mucosos en bronquios segmentarios. Leve derrame pleural bilateral de mayor cuantía a izquierda y menor cuantía a derecha.